Tomografía computada de tórax
Hallazgos: Árbol traqueobronquial principal permeable. Grandes vasos mediastínicos de trayecto y calibre normal. Nódulo de 1 cm de diámetro en el segmento basal anteromedial del LII., sin variaciones. Nódulo de 4 mm en el segmento lingular inferior, sin variaciones. Nódulo subpleural de 5 mm en el lóbulo medio y nódulo de 2 mm en el segmento apicoposterior del lóbulo superior izquierdo, sin variaciones. No se observa derrame pleural. No se observa linfonodos mediastínicos aumentados de tamaño. Corazón de tamaño normal.
Impresión: Control de nódulos pulmonares sin variaciones respecto a TC previa.